TC de tórax

Hallazgos:
Tráquea y bronquios fuentes permeables. En el segmento superior del LII, se identifica una masa de 4 cm, de contornos lobulados mal definidos, con centro hipodenso, que amputa el bronquio segmentario. Se identifican otras múltiples imágenes nodulares, de similares características, en segmento superior del LID de 32 mm, en el segmento posterior del LID de 21 mm, en el LSD de 14 mm marginada por vidrio esmerilado y asociado a bronquiectasias por tracción, en el segmento apicoposterior del LSI de 20 mm y en el segmento posterior del LII de 23 mm. Se asocia a áreas nodulares en vidrio esmerilado, de distribución multifocal y nódulos sólidos pulmonares de hasta 5 mm de distribución al azar. Imágenes quísticas pulmonares bilaterales, inespecíficas. Leve derrame pleural izquierdo, en relación a la masa previamente descrita. Corazón de tamaño normal. Pericardio sin alteraciones. Grandes vasos mediastínicos de trayecto y calibre normales. El tronco de la arteria pulmonar mide 25 mm. Ateromatosis aórtica, con placas de predominio hipodenso. Múltiples adenopatías mediastínicas bilaterales e hiliares izquierdas de hasta 14 mm de eje menor, con centro hipodenso. Adenopatías en cadena yugular interna izquierda, conformando un conglomerado de hasta 30 mm. Fractura por aplastamiento de T12. Hemangiomas vertebrales múltiples. No se observan lesiones destructivas.

Impresión:
Masas y nódulos pulmonares, de aspecto neoplásico, y áreas nodulares de vidrio esmerilado, posiblemente en el mismo contexto. Adenopatías mediastínicas bilaterales, hiliares y de cadena yugular interna izquierda, de aspecto neoplásico. Leve derrame pleural izquierdo. Fractura por aplastamiento de T12.